TC DE TÓRAX

HALLAZGOS:
Árbol traqueobronquial principal permeable. Pulmones expandidos, no presentando imágenes de condensación ni nódulos. Corazón y vasos mediastino de calibre y trayecto normal. No se demostró adenopatías mediastínicas, hiliares ni supraclaviculares. No se demostró lesiones óseas sospechosas.

IMPRESIÓN DIAGNÓSTICA:
Sin evidencia de diseminación torácica.